TC DE TÓRAX

DESCRIPCIÓN DE HALLAZGOS:
Árbol tráqueo bronquial permeable. No se observan focos de condensación. El nódulo sólido del segmento superior del LII a aumentado discretamente de tamaño ahora mide 11 mm (previamente 10 mm (imagen 56). El pequeño nódulo descrito anteriormente en el segmento basal posterior del LID no presenta cambios (Imagen 87). No se observan otros nódulos. Superficie pleural y pericardio sin alteraciones. Corazón de tamaño normal. Grandes vasos mediastínicos de calibre y trayecto normal. Esqueleto osea torácico sin lesiones traumaticas ni infiltrativas. Cambios degenerativos en columna dorsal. Reservorio subcutáneo pectoral derecho con catéter con su extremo distal en aurícula derecha.

IMPRESIÓN DIAGNÓSTICA:
Discreto aumento de tamaño del nódulo pulmonar izquierdo.